TC de tórax
Descripción de hallazgos: Árbol traqueo-bronquial principal permeable. Parénquima pulmonar sin imágenes de condensación ni nódulos sospechosos. Superficie pleural y pericardio sin alteraciones. Corazón y grandes vasos mediastínicos sin alteraciones. Linfonodos mediastínicos de tamaño conservado. No se observa lesiones óseas traumáticas ni destructivas.
Impresión diagnóstica: Estudio sin evidencia de diseminación torácica de primario conocido.